Descripción de hallazgos:
Examen técnicamente adecuado, con buena opacificación de la arteria pulmonar y sus ramas. No se observan defectos de llene en el árbol arterial pulmonar compatibles con trombos. Tronco de la arteria pulmonar de 25 mm de diámetro. Cámaras cardiacas de tamaño conservado, con relación VD/VI < 1. Grandes vasos mediastínicos de trayecto normal. Extensas placas ateromatosas de superficie irregular en el arco aórtico y aorta torácica descendente con algunas placas ulceradas y calcificaciones. Fragmento lineal de placa a nivel de la aorta descendente torácica-abdominal. No se observan linfonodos mediastínicos aumentados de tamaño. Superficies pleurales y pericardio sin alteraciones. Árbol traqueo-bronquial principal permeable, con algunas secreciones en ambos bronquios fuentes y engrosamiento de la pared bronquial. Severo enfisema centrolobulillar y paraseptal difuso, acentuado hacia apical, con algunas bulas, la de mayor tamaño de hasta 4 cm de diámetro en el LSI. Opacidad de relleno alveolar focal periférica que contacta la pleura, de 25 mm de diámetro. Atelectasias subsegmentarias en la língula y LM. No se observa derrame pleural. Pericardio sin alteraciones. Esqueleto torácico sin lesiones traumáticas ni infiltrativas evidentes. En imágenes de abdomen superior se observan dos lesiones focales hepáticas, hipodensas, de 10 mm de diámetro aproximadamente en el domo hepático derecho.

Impresión diagnóstica:
Examen sin evidencia de tromboembolismo pulmonar. Opacidad de relleno alveolar del LID que puede corresponder a zona de proceso infeccioso versus lesión de origen neoplásico. Se sugiere controlar. Severo enfisema pulmonar buloso. Extensa ateromatosis de la aorta descendente con placas de aspecto vulnerable.